TC de tórax

Hallazgos:
Tráquea y bronquios principales permeables. Engrosamiento bronquial difuso y algunos tapones mucosos de vía aérea distal principalmente en lóbulo medio, língula y lóbulos inferiores. Algunos nódulos centrolobulillares tenue bilaterales, los mayores en el segmento lateral del lóbulo medio. Pequeños focos de relleno alveolar periféricos en los segmentos medial del lóbulo medio, língula inferior y peribroncovascular basal posterior en el lóbulo inferior izquierdo. Tenue vidrio esmerilado periférico bilateral en lóbulos inferiores asociado a fino retículo y escasas bronquiolectasias por tracción, sin panalización. Leve enfisema pulmonar paraseptal y centrolobulillar. Nódulos sólidos de 6 mm en el segmento ápico-posterior del lóbulo superior izquierdo (Img 97) y de 5 mm en el segmento basal lateral del lóbulo inferior derecho (imagen 172, 213). Pequeño focos de engrosamiento pleural en los lóbulos superiores, inespecíficos. No se observa derrame pleural. Corazón de tamaño normal. Calcificaciones en la pared aórtica. Grandes vasos mediastínicos de trayecto y calibre normales. Linfonodos mediastínicos de tamaño normal. Esqueleto torácico sin lesiones traumáticas ni infiltrativas evidentes. Prótesis mamarias.

Impresión:
Signos inflamatorios bilaterales de la vía aérea pequeña. Pequeños focos de relleno alveolar en língula y lóbulo medio. Enfermedad pulmonar intersticial leve, con escasos elementos de fibrosis. Nódulos pulmonares bilaterales de naturaleza indeterminada. Leve enfisema pulmonar. Ateromatosis cálcica aórtica.